TC de tórax

Hallazgos:
Aorta y arteria pulmonar permeables, de calibre normal. Corazón de tamaño normal. No se observa derrame pericárdico. No se observan adenopatías mediastínicas. Tráquea y bronquios principales permeables. Pulmones bien insuflados. Persisten incontables imágenes nodulares mal delimitadas, algunas sólidas y otras con densidad en vidrio esmerilado en ambos campos pulmonares, sin variaciones significativas al comparar con examen previo. Las de mayor tamaño en el segmento posterior del lóbulo superior derecho mide 5,7 cm, con sutura metálica en su espesor, se observa otra imagen de aspecto sólido periférica en el segmento anterior del lóbulo superior derecho bilobulada de 6 cm de diámetro mayor, también sin cambios al comparar con examen anterior. No se observa derrame pleural.

Impresión diagnóstica:
Control de Ca pulmonar, sin cambios respecto a examen previo.